Informe de TC de tórax
Hallazgos: Tubo de traqueostomía. . Cateter subclavio derecho en aurícula derecha. Sonda nasogástrica normosituada. Árbol tráqueo-bronquial principal permeable. Grandes vasos mediastínicos de trayecto y calibre normal. Banda parenquimatosa en el lóbulo inferior derecho asociado a imagen en vidrio esmerilado bibasal, compatibles con fenómenos hipoventilatorios. No se observa derrame pleural. No se observa linfonodos mediastínicos aumentados de tamaño. Corazón de tamaño normal.